Informe de TC de tórax

Hallazgos:
Vía aérea principal permeable. Cambios postquirúrgicos pulmonares derechos. Progresión en el tamaño de los nódulos pulmonares bilaterales. Por ejemplo el de mayor tamaño ubicado en segmento posterior del lóbulo inferior izquierdo antes medía 20 mm y actualmente 25 mm (imagen 232). Los restantes nódulos más pequeños también muestran leve aumento de tamaño y aquellos cavitados actualmente presentan pared más gruesa y nodular (imagen 173, 213, 228). A modo de ejemplo el nódulo del segmento anterior del lóbulo inferior derecho que medía 8 mm, actualmente mide 10 mm (imagen 173). No han aparecido nuevos nódulos. Persiste estable el área peribronquial en vidrio esmerilado en el segmento basal posterior del LII. No se observa derrame pleural. Corazón de tamaño normal. Grandes vasos mediastínicos de calibre normal. Ateromatosis aórtica. Variante anatómica de arteria subclavia derecha aberrante, con tenues calcificaciones parietales. No se observa adenopatías mediastínicas. Tampoco se identifican lesiones óseas destructivas. Reservorio de quimioterapia en región pectoral derecha, con extremo distal del catéter en la vena cava superior.

Impresión:
Progresión en el tamaño de los nódulos pulmonares bilaterales. Resto de estudio sin cambios significativos.